Tomografía computada de tórax

Hallazgos:
Examen técnicamente adecuado, con buena opacificación de la arteria pulmonar y sus ramas. No se observan defectos de llene en el árbol arterial pulmonar compatibles con trombos. Tronco de la arteria pulmonar de 27 se mm de diámetro. Cámaras cardiacas de tamaño conservado, con relación VD/VI < 1. Grandes vasos mediastínicos sin alteraciones. No se observan linfonodos mediastínicos mayores de 10 mm. Superficies pleurales sin alteraciones. Leve derrame pericárdico. Árbol traqueo-bronquial principal permeable. Áreas de opacidad en vidrio esmerilado en ambos campos pulmonares, de predominio central perihiliar y peribroncovascular. Se asocia leve engrosamiento liso septal. Pequeñas opacidades nodulares centrolobulillares de predominio en lóbulos superiores y engrosamiento bronquial difuso. Imagen cistoídea de 5 mm en el segmento basal posterior del lóbulo inferior derecho. No se identifican imágenes de condensaciónni nódulos pulmonares sospechosos. Atelectasias bibasales. Esqueleto torácico sin lesiones infiltrativas ni destructivas evidentes.

Impresión:
Examen sin evidencias de tromboembolismo pulmonar. Opacidades en vidrio esmerilado de predominio central perihiliar, de aspecto congestivo. Pequeños nódulos centrolobulillares y engrosamiento bronquial difuso, hallazgos que pueden estar en contexto de hábito tabáquico. Leve derrame pericárdico.